Tomografía computada de tórax
Descripción de hallazgos: Válvula aórtica de velos finos no calcificados. Aorta ascendente de calibre normal. No se demostró engrosamientos parietales de la aorta ascendente, los troncos supraaórticos proximales ni en la aorta descendente torácica. Mínimo ateroma caracterizado placa no calcificada, de superficie lisa en el arco segmento descendente la aorta torácica. Corazón de tamaño normal. Arteria pulmonar de calibre conservado. Ambas arterias subclavias de calibre normal. Tráquea y bronquios principales permeables. Pulmones adecuadamente insuflados, sin imágenes de condensación ni nódulos. No hay alteración de la pleura, ni pericardio.
Impresión: Leve ateroma del arco y segmento descendente de la aorta torácica. No se demostró cambios inflamatorios actuales de la pared aórtica, ni los troncos supraaórticos en este estudio.